Hallazgos: Se obtiene contraste adecuado de la arteria pulmonar y sus ramas. El tronco de la arteria pulmonar se observa de calibre normal. No se observa defectos de llene sugerentes de trombo. En el segmento anterior del lóbulo superior izquierdo se identifica un foco de condensación periférico de base pleural, sin broncograma aéreo, con un centro de menor densidad de aproximadamente 1,5 cm. de diámetro. En la periferia de este foco de condensación se observa algunos vasos contrastados. Importante disminución de volumen del lóbulo inferior izquierdo, con agrupamiento y dilatación de las estructuras bronquiales de los segmentos basal, antero medial y basal lateral, los cuales confluyen en una densidad nodular de aproximadamente 12 mm. de diámetro , la que se sugiere controlar. Escasas imágenes de enfisema en ambos pulmones. Derrame pleural laminar a izquierdo. Linfonodo aorto pulmonar discretamente aumentado de tamaño, alcanzando un diámetro en el eje menor de 12 mm. También se observa algunos linfonodos hiliares izquierdos discretamente aumentados de tamaño. Cámaras cardiacas de tamaño dentro de rangos normales. No se observa derrame pericárdico.
Impresión: Foco de condensación periférico de base pleural pulmonar izquierdo. Los diagnósticos diferenciales incluyen neumonia , infarto y neoplasia. La no visualizacion de trombos, la presencia de vasos contrastados en la periferia del foco de condensación , el centro hipodenso y la presencia de linfonodos reactivos en el hilio izquierdo , inclinan a pensar mas en un foco de neumónico posiblemente en vias de abscedación. Se sugiere control.